Informe de TC de tórax
Hallazgos: Tráquea y bronquios principales permeables. Múltiples nódulos no calcificados en el parénquima pulmonar de 4.5 mm límite entre el segmento anterior y posterior del lóbulo superior derecho. De 2 mm en segmento anterior del lóbulo superior izquierdo. De 3.4 mm en segmento apico posterior de este mismo lóbulo. De 2 mm a nivel paracisural a izquierda. De 2.5 mm en segmento superior del lóbulo inferior derecho. 2 nódulos de 2.7 y 3. mm en segmento posterior del lóbulo inferior izquierdo. Un nódulo de 3.7 m en segmento basal antero medial del lóbulo inferior izquierdo. Bronquiectasia cilíndrica aislada basal del lóbulo inferior izquierdo. No observo focos de condensación. No observo derrame pleural. En el mediastino no hay adenopatías. Las estructuras vasculares mediastínicas son de calibre normal. Corazón de tamaño normal. No hay alteraciones pericárdicas. Esófago torácico de características normales.
Impresión diagnóstica: Múltiples nódulos pulmonares, de aspecto tomográfico indeterminado.